Informe de TC de tórax

Descripción de hallazgos:
Árbol traqueo-bronquial principal permeable. Pulmones adecuadamente insuflados, sin imágenes de condensación. Nódulo de 7 mm en el segmento basal anterior del lóbulo inferior derecho. Nódulo calcificado de borde lobulado de 6 mm en el segmento basal lateral del lóbulo inferior izquierdo de similares características a las descritas en estudios anteriores. Opacidades reticulares periféricas en región posterior y basal de lóbulos inferiores. Atelectasia lineal basal izquierda. Cisuras oblicuas engrosadas hacia posterior. Engrosamiento pleural basal derecho y en ápices de aspecto cicatricial. Corazón de tamaño normal. Pericardio sin alteraciones. Grandes vasos mediastínicos de trayecto y calibre normales. Calcificaciones parietales en arco aórtico. No se observan linfonodos mediastínicos aumentados de tamaño. Se observa algunos linfonodos mediastínicos calcificados. Esqueleto torácico sin lesiones traumáticas ni infiltrativas evidentes.

Impresión:
Nódulos pulmonares sin cambios según informe de tomografía previa.